Tomografía computada de tórax

Hallazgos:
Árbol traqueo bronquial permeable. Grandes vasos mediastínicos de calibre y trayecto conservado, con algunas placas cálcicas parietales en arco aórtico. Secuelas actínicas en el ápice del pulmón derecho, sin cambios. Opacidad lineal de 14 mm. en el lóbulo medio del pulmón derecho, compatible con cambios cicatriciales. No se observa nódulos ni masas pulmonares. Adenopatías mediastínicas en ventana aorto - pulmonar de hasta 11 mm. de diámetro menor , sin cambios. Corazón de tamaño normal. Dilatación difusa del esófago torácico, sin variación.

Impresión:
Control Ca. de mama, sin evidencias de diseminación pulmonar. Adenopatía mediastínica.